Tomografía computada de tórax

Descripción de hallazgos:
Árbol tráqueo-bronquial principal permeable. Grandes vasos mediastínicos de trayecto y calibre normal. Linfonodos mediastínicos aumentados de tamaño, de hasta 15 mm. Aumento de la densidad en ambos pulmones, caracterizado por un patrón de densidades reticulares intralobulillares, vidrio esmerilado y bronquiolectasias por tracción (esto ultimo sugiere desarrollo de fibrosis). La distribución es predominantemente periferica y basal. Hay algunas zonas de panalización, pero no es el hallazgo predominante. El seno costofrenico posterior del LID está respetado. No se observa derrame pleural. Corazón de tamaño normal.

Impresión diagnóstica:
Enfermedad pulmonar difusa con elementos de fibrosis. El patrón no es característico de UIP. Considerando el antecedente de enfermedad renal crónica, considerar la posibilidad de compromiso pulmonar secundario a vasculitis.